TC de tórax

Hallazgos:
Vía aérea principal permeable. Engrosamiento bronquial bilateral, de predominio central. Bandas gruesas en el pulmón izquierdo asociado a bronquiolectasias por tracción, de aspecto cicatricial; se asocian a disminución del volumen pulmonar y a nódulos calcificados bilaterales, benignos. Patrón en mosaico de perfusión en el pulmón izquierdo y en el lóbulo superior derecho, con diminución de calibre de los vasos en las áreas de menor atenuación. No se observan focos de condensación ni nódulos sospechosos. No se observa derrame pleural ni neumotórax. Corazón aumentado de tamaño, con dilatación de la aurícula y ventrículo derechos. Aumento de grosor de la pared del VD hasta 5 mm. Leve derrame pericárdico. Arteria pulmonar permeable, de 29 mm, asimetría del calibre de las ramas pulmonares lobares, segmentarias y subsegmentarias, con menor calibre a izquierda. Aorta y vasos supraaórticos permeables de calibre normal. Ateromatosis aórtica y coronaria. Mínima dilatación de arterias bronquiales izquierdas. Menor calibre de la vena yugular interna izquierda, puede reflejar secuela de trombosis. Adenopatías cervicales inferiores izquierdas de hasta 15 mm; paraaórtica, hiliar derecha y en cadenas mamarias internas de hasta 10 mm a izquierda. También se identifican conglomerados adenopáticos paracardíacos bilaterales de hasta 15 mm a izquierda, evidenciando realce progresivo en fase tardía. Lesión lítica de 28 mm en el aspecto anterior del cuerpo vertebral L1, de aspecto agresivo, sin componente de partes blandas asociado. Tiroides de tamaño normal, con nódulo calcificado 6 mm a izquierda.

Impresión:
Adenopatías cervicales bajas y en cadena mamaria interna izquierdas y mediastínicas. Signos de hipertensión pulmonar. Atelectasias cicatriciales y signos de bronquiolitis constrictiva a izquierda. Leve derrame pericárdico. Ateromatosis aortocoronaria.